Informe de TC de tórax

Hallazgos:
Árbol traqueo-bronquial principal permeable. Pulmones adecuadamente insuflados, sin focos de condensación. Pequeños nódulos de 3 mm de diámetro en los segmentos apical del lóbulo superior derecho y superior del lóbulo inferior derecho. No se observa derrame pleural ni neumotórax. Superficies pleurales y pericardio sin alteraciones. Corazón de tamaño normal. Grandes vasos mediastínicos de trayecto y calibre normales. No se observa linfonodos mediastínicos aumentados de tamaño. Esqueleto torácico sin lesiones traumáticas ni infiltrativas evidentes. Cambios quirúrgicos en la región de la unión gastroesofágica del tipo fundoplicatura, con ascenso de ésta al tórax.

Impresión:
Pequeños nódulos pulmonares derechos de naturaleza inespecífica